Tomografía computada de tórax

Hallazgos:
Árbol traqueo bronquial principal permeable. No se observan focos de condensación. Algunos nódulos pulmonares bilaterales (al menos 10), el mayor de 6 mm en relación a la cisura menor. Finas opacidades reticulares y en vidrio esmerilado periféricas en el lóbulo medio, asociadas a leve engrosamiento septal. Mínimo enfisema paraseptal apical derecho. No se identifica derrame pleural. Grandes vasos mediastínicos de trayecto y calibre normales. Ateromatosis aórtica parcialmente calcificada, de superficie irregular, identificándose placas con pequeñas úlceras en la aorta descendente. Cavidades cardíacas de tamaño normal.No se observa derrame pericárdico. No se identifican linfonodos mediastínicos aumentados de tamaño.

Impresión:
Nódulos pulmonares bilaterales de naturaleza indeterminada. Enfisema pulmonar leve. Tenues opacidades reticulares en el lóbulo medio, inespecíficas. Extensa ateromatosis aórtica con placas de aspecto vulnerable en aorta descendente.